Hallazgos: Vía aérea principal permeable. No se observa focos de condensación. Atelectasias en banda en lóbulo medio y lóbulos inferiores. Quiste aéreo en el segmento posterior del lóbulo superior derecho de 17 mm. Leve enfisema centrolobulillar. Derrame pleural laminar bilateral. Grandes vasos mediastínicos permeables y de calibre conservado. Placas de ateroma parietales aórticas. Corazón levemente aumentado de tamaño forma global. Calcificaciones del anillo mitral y de las arterias coronarias. No se identifica adenopatías mediastínicas. Pequeña hernia hiatal por deslizamiento. Sonda enteral avanzada a estómago. Esqueleto torácico sin lesiones infiltrativas ni traumáticas. Catéter subclavio izquierdo con extremo distal en vena braquiocefálica izquierda.
Impresión: Atelectasias bilaterales y derrame pleural laminar bilateral. Resto sin cambios significativos.